TC DE TÓRAX

HALLAZGOS:
Tráquea y bronquios principales permeables. No han aparecido nódulos pulmonares. Pequeña opacidad nodular peribronquiolar de 3 mm en el segmento superior del lóbulo inferior izquierdo (imagen 192), sin cambios desde 2017. Trazas de enfisema centrolobulillar y leve enfisema paraseptal. No se observa derrame pleural. Corazón de tamaño normal. Pericardio sin derrame. Grandes vasos mediastínicos permeables y de calibre normal. Ateromatosis aórtica y supraaórtica. Reservorio de quimioterapia en región pectoral derecha con extremo de catéter en unión cavoatrial. No se observan linfonodos mediastínicos mayores a 10 mm. Lesión de densidad adiposa en el espesor del músculo deltoides derecho, parcialmente visible. Esqueleto torácico sin lesiones de aspecto agresivo. Cambios degenerativos en la columna dorsal. Muy pequeños nódulos hipodensos tiroideos.

IMPRESIÓN DIAGNÓSTICA:
Examen sin hallazgos de diseminación torácica. Enfisema pulmonar leve. Ateromatosis aórtica y supraaórtica.